HALLAZGOS:
Vía aérea principal permeable con secreciones en el bronquio fuente derecho y el bronquio del LID. Tubo traqueal con extremo a 35 mm. de la carina. Marcada alteración de la arquitectura del parénquima pulmonar, caracterizada por extenso enfisema centro-lobulillar y paraseptal. Bulas bilaterales, la mayor en lóbulo inferior izquierdo, ya evidenciada en estudio previo. Atelectasias cicatriciales de lóbulos superiores, mayor a izquierda, sin cambios significativos. Foco de relleno alveolar en segmento basal posterior del LII que no estaba presente en estudio anterior. Atelectasia basales posteriores derechas. No se observa derrame pleural en este control. Corazón de tamaño normal. Sonda de marcapaso con extremo distal en ventrículo derecho. Grandes vasos mediastínicos de trayecto y calibre normales. Calcificaciones parietales de la aorta y arterias coronarias. No se observan linfonodos mediastínicos mayores a 10 mm. Esqueleto torácico sin lesiones destructivas. Aumento del tamaño de la tiroides. Sonda enteral con extremo distal en estómago.

IMPRESIÓN:
Foco de condensación en segmento posterior basal del lóbulo inferior izquierdo, no presente en estudio anterior Regresión del derrame pleural. Enfisema pulmonar y cambios cicatriciales de lóbulos superiores. Arterioesclerosis aórtica y coronaria.